TC de tórax
Hallazgos: Tráquea y bronquios principales permeables. Engrosamiento bronquial bilateral mayor en los lóbulos inferiores. Pulmones adecuadamente insuflados. No se observan condensaciones. Engrosamiento cisural e intersticial periférico de predominio en los lóbulos superiores y bases pulmonares. Extensas áreas en vidrio esmerilado en mosaico bilateral que se mantienen en espiración. Se observan múltiples nódulos calcificados bilaterales de ubicación al azar, el mayor se ubica en el segmento lateral y mide 5 mm (imagen 94). Pleura y pericardio de aspecto normal. Corazón aumentado de tamaño a expensas principalemente de la aurícula izquierda. Dilatación del tronco de la arteria pulmonar, mide 38 mm y de las arterias segmentarias. También se observa dilatación venosa pulmonar. Calcificación parietal en arteria innominada. Linfonodos mediastínicos e hiliares de tamaño y aspecto normal. Esqueleto torácico sin lesiones traumáticas ni infiltrativas evidentes. Nódulo en el tercio superior de la corteza renal derecha de 10 mm, impresiona de aspecto quístico.
Impresión: Cardiomegalia. Signos de hipertensión pulmonar y congestión vascular. Los hallazgos pulmonares descritos con mayor probabilidad están en el contexto de un edema pulmonar.